Hallazgos:
Arbol traqueobronquial principal permeable. Al igual que en estudio previo se reemplaza en la mayor parte del parénquima del pulmón izquierdo por bronquiectasias quísticas, opacidad homogénea con densidad de partes blandas quedando muy escaso parénquima pulmonar remanente hacia apical, lo que se ha hecho más evidente que en el estudio precedente. Persiste también la importante disminución de volumen del campo pulmonar izquierdo. En el pulmón derecho persiste importante disminución de volumen asociada a bronquiectasias cilíndricas y quísticas múltiples del lóbulo medio, sin variación significativa. En el lóbulo superior derecho segmento apical persiste una imagen quística de paredes finas, que no ha variado significativamente. Numerosas bronquiectasias cilíndricas y quísticas distribuidas en todos los segmentos del pulmón derecho, con respeto relativo de los segmentos basal anterior y lateral. Extensas áreas hipodensas con aspecto de secuelas obliterativas comprometiendo fundamentalmente los segmentos basal medial, basal posterior, y segmento anterior del lóbulo superior. Nódulo peribronquial de 12 mm. de segmento posterior del LSD, no evidente en estudio previo. Adenopatías en el hilio pulmonar derecho, región paratraqueal inferior y subcarinal, de hasta 15 mm de diámetro que han aumentado de tamaño respecto a control previo. Aumento de calibre de arteria bronquial para el pulmón izquierdo, lo cual se origina del aspecto lateral izquierdo de la aorta descendente, aproximadamente a nivel de arteria pulmonar derecha. La arteria pulmonar persiste aumentada de calibre, alcanzando 2,5 cm (aorta ascendente mide 1,8 cm).

Impresión:
Control de secuelas parenquimatosas pulmonares, en el presente control se observa reemplazo prácticamente completo del campo pulmonar izquierdo por bronquiectasias y fibrosis homogénea del parénquima. Respecto a control previo han aumentado de tamaño adenopatías paratraqueales inferiores y del hilio pulmonar derecho. Persisten extensas secuelas obliterativas y bronquiectasias de la mayor parte de los segmentos del campo pulmonar derecho. Nódulo peribronquial del LSD.